TC DE TÓRAX
DESCRIPCIÓN DE HALLAZGOS: Árbol traqueo bronquial permeable. Traqueocele hacia el aspecto posterior y lateral derecho de la tráquea, sin cambios. Ha disminuido el compromiso parenquimatoso, especialmente en el pulmón derecho, actualmente se observan áreas parcheadas de condensación rodeadas por vidrio esmerilado de menor intensidad y extensión. Persiste nódulo de 8 mm en el segmento lingular. Derrame pleural leve a derecha, menor del 25% del volumen del hemitórax, sin signos de complicación. No se observa derrame pleural a izquierda. Corazón de tamaño normal. Grandes vasos mediastínicos de calibre y trayecto conservado. Ateromatosis aórtica leve. Linfonodos mediastínicos levemente aumentados de tamaño. Las adenopatías paratraqueales anteriormente descritas han disminuido de tamaño, actualmente miden menos de 10 mm. Esqueleto sin lesiones traumáticas ni destructivas actuales. Fracturas costales izquierdas antiguas, sin cambios. Catéter venoso central con su extremo distal en aurícula derecha. Moderada ascitis, no presente previamente. Signos de daño hepático crónico.
IMPRESIÓN: Disminución del compromiso pulmonar al comparar con el estudio previo, que puede corresponder a una manifestación menos habitual de una hemorragia alveolar (predominio unilateral). El patrón de vidrio esmerilado agudo asimétrico puede ser observado también en casos de compromiso infeccioso. Un edema asimétrico impresiona poco probable por su evolución. Derrame pleural derecho que no estaba presente en el estudio anterior. Ascitis moderada.